Tomografía computada de tórax
Hallazgos: Árbol traqueobronquial principal permeable. Se observan al menos cinco nódulos pulmonares, a derecha el mayor de ellos adyacente a la vena pulmonar inferior de 6 mm (imagen 171). En el lado izquierdo nódulo en la língula superior de 6 mm (imagen 148), adyacente al mediastino. Trazas de enfisema centrolobulillar. Las superficies pleurales y pericardio sin alteraciones. Corazón de tamaño normal. Grandes vasos mediastínicos de calibre y trayecto conservado. Ateromatosis del cayado de la aorta. Adenopatías mediastínicas e hiliares izquierdas de hasta 10 mm. Esqueleto torácico sin lesiones óseas traumáticas ni destructivas evidentes. Hallazgos. Nódulos pulmonares bilaterales compatibles con metástasis. Adenopatías mediastínicas e hiliares izquierdas. Ateromatosis aórtica.